Tomografía computada de tórax
Descripción de hallazgos: Árbol traqueo-bronquial principal permeable. Pulmones hipoinsuflados, con extensas condensaciones en segmentos basales de ambos campos pulmonares. No se observan nódulos sospechosos. No se observa derrame pleural ni pericárdico. Corazón de tamaño normal. Grandes vasos mediastínicos de trayecto y calibre normales. No se observan linfonodos mediastínicos aumentados de tamaño. Esqueleto torácico sin de lesiones traumáticas ni destructivas.
Impresión: Hallazgos compatibles con neumonía aspirativa bilateral.